Informe de TC de tórax

Descripción de hallazgos:
Vía aérea principal permeable. Focos de condensación bilaterales de predominio periférico y en menor medida peribroncovasculares, de menor tamaño respecto a estudio previo, particularmente a izquierda. Ya no se observa lesiones pulmonares cavitadas. Atelectasia subtotal de lóbulos inferiores, mayor a derecha. Bandas atelectásicas en lóbulos superiores y lóbulo medio. Trazas de enfisema centroacinar. Aumento del derrame pleural derecho, actualmente de moderada cuantía y densidad líquida, con leve realce de las hojas pleurales y signos de loculación en el hemitórax superior. Finas imágenes lineales hiperdensas pleuroparenquimatosas en los tercios medio e inferior. Leve neumotórax derecho, posiblemente dentro de contexto post punción reciente. Drenaje pleural tipo pigtail con extremo distal enel receso costofrénico posteromedial derecho, se ha resuelto sólo el bolsillo de líquido ubicado a este nivel. Corazón de tamaño normal. Leve derrame pericárdico. Ateromatosis cálcica de arterias coronarias. Grandes vasos mediastínicos permeables, de calibre normal. El tronco de la arteria pulmonar mide 27 mm. Ateromatosis aórtica. Pequeñas adenopatías paratraqueal inferior e hiliares a derecha de 10 mm. No se observa lesiones óseas de aspecto infiltrativo. Pequeño nódulo tiroideo hipodenso de 5 mm en el lóbulo izquierdo. Signos de daño hepático crónico y esplenomegalia.

Impresión:
Focos de condensación multifocales, de menor tamaño que en examen previo. Moderado derrame pleural derecho, con signos de complicación. Atelectasias bilaterales. Leve derrame pericárdico. Pequeñas adenopatías paratraqueal inferior e hiliares a derecha.